Hallazgos:
Vía aérea principal permeable. No se observa focos de condensación ni nódulos pulmonares sospechosos. Pequeño nódulo sólido de 4 mm en el segmento apicoposterior de lóbulo superior izquierdo (imagen 100, serie 2). Algunas bandas parenquimatosas en lóbulo superior derecho y en lóbulos inferiores, de aspecto residual. Quiste pulmonar de 20 mm en el lóbulo inferior derecho, inespecífico y mínimo enfisema pulmonar centrolobulillar. No se observa derrame pleural. Superficie pleural lisa. Grandes vasos mediastínicos permeables. Placas de ateroma parietales aórticas parcialmente calcificadas, algunas de superficie irregular en el arco. Troncos supraaórticos elongados. Disminución de calibre de la vena yugular interna derecha. Corazón de tamaño conservado, no se observa derrame pericárdico. Linfonodos mediastínicos de tamaño normal. Hernia hiatal por deslizamiento, con fondo gástrico ascendido al tórax. Leve acuñamiento del cuerpo vertebral T12. No se observa lesiones óseas destructivas.

Impresión:
Pequeño nódulo pulmonar izquierdo, de naturaleza indeterminada. Ateromatosis aórtica. Hernia hiatal. Disminución de calibre de la vena yugular interna derecha, que puede corresponder a secuela de trombosis. Acuñamiento vertebral dorsal inferior.